HALLAZGOS:
Árbol tráqueo-bronquial principal permeable. Como variante anatómica normal, se observa emergencia del bronquio del lóbulo superior derecho desde la tráquea. Grandes vasos mediastínicos de trayecto y calibre normal. Pulmones bien insuflados, sin sombras de condensación. Nódulo de 4mm de diámetro en el segmento lingular superior. Dos nódulos de 5mm de diámetro paracisurales derechos. Nódulo subpleural de 4mm de diámetro en segmento lateral del lóbulo medio. Nódulo subpleural de 4mm de diámetro en segmento anterior basal del lóbulo inferior derecho. Dos nódulos subpleurales de 5mm de diámetro en segmento lateral basal del lóbulo inferior izquierdo. No se observa derrame pleural. No se observa linfonodos mediastínicos aumentados de tamaño. Corazón de tamaño normal. Estructura ósea sin alteraciones

IMPRESIÓN:
Nodulos pulmonares adosados a las superficies pleurales, posiblemente linfonodos intrapulmonares. Nodulo subcentimetrico lingular de naturaleza indeterminada.